TC de tórax

Hallazgos:
En territorio vascular destaca escasa cantidad de contraste para el pulmon izquierdo, particularmente el lóbulo inferior, lo que impresiona se secundario a disminución del flujo debido a un daño pulmonar crónico. En la región distal de la arteria pulmonar principal, hacia el lóbulo inferior, se observa un pequeño defecto de llene lineal que puede corresponder a un trombo crónico. En el territorio vascular pulmonar del lado derecho no se observan defectos de llene. El tronco de la arteria pulmonar principal mide 25 mm. Corazón de tamaño normal. La relación ventrículo derecho - ventrículo izquierdo es menor de 1. Aorta torácica de calibre conservado. Placa de ateroma calcificada en el cayado y aorta descendente y escasas en la aorta ascendente. Tráquea de calibre normal. Disminucion significativa del calibre del bronquio fuente. Engrosamiento bronquial bilateral difuso, mayor a izquierda. Disminución de volumen y de la densidad global del pulmón izquierdo, especialmente en el lóbulo inferior. A derecha se observan algunas imágenes de enfisema y también zona de disminución de la densidad del parénquima con aspecto de obstrucción bronquial. Derrame pleural bilateral mayor a izquierda. Lóbulo tiroideo izquierdo aumentado de volumen. Aerobilia como hallazgo incidental.

Impresión:
Pequeño trombo lineal de aspecto crónico en arteria pulmonar izquierda. Disminución de calibre del bronquio fuente izquierdo. Signos de bronquiolitis constrictiva. Derrame pleural bilateral mayor a izquierda.